TC DE TÓRAX

HALLAZGOS:
Vía aérea central principal es permeable. No observo imágenes de condensación ni nódulos mayores de 4 mm. Atelectasias subsegmentarias bibasales. En la base pulmonar izquierda tiene aspecto en cuña, con base pleural. Derrame pleural izquierdo laminar. Pericardio sin alteraciones. Corazón de tamaño normal. Grandes vasos mediastínicos de calibre normal, permeables a nivel del mediastino. No observo linfonodos mediastínicos aumentado de tamaño. Esqueleto torácico sin lesiones traumáticas ni infiltrativas evidentes. Implantes mamarios bilaterales en posición retroglandular asociado a aumento de atenuación del tejido adiposo de la pared torácica anterior y enfisema de las partes blandas que incluye hasta la región supraclavicular bilateral, sin colecciones evidentes.

IMPRESIÓN:
Edema y enfisema de espacio subcutáneo de la región torácica anterior bilateral que puede del contexto de cambios post quirúrgicos de inserción de implantes mamarios, sin colecciones. Correlacionar con antecedentes. Atelectasias bibasales y derrame pleural izquierdo láminar. La atelectasia en cuña de la base pulmonar izquierda podría estar en contexto de tromboembolismo, el que no se puede descartar en este estudio no dirigido. Correlacionar con antecedentes y de estimarse necesario complementar con AngioTC.